TC de tórax
Descripción de hallazgos: Árbol Traqueo-bronquial principal permeable. Leve dilatación bronquial en segmentos basales posteriores de ambos lóbulos inferiores. No se observan imágenes de condensación. Pequeños focos de relleno alveolar y vidrio esmerilado subpleural, con algunas opacidades pleuroparenquimatosas en segmento anterior del lóbulo superior derecho y en segmento superior de la língula. Pequeños nódulos sólidos de 5 mm en el segmento superior del lóbulo inferior derecho (imagen 172), de 3 mm en segmento posterior del lóbulo superior derecho (imagen 109), de 2 mm en lóbulo medio (imagen 121) y en segmento apical de lóbulo superior derecho (imagen 92). Otros pequeños nódulos pulmonares de hasta 4 mm, algunos de morfología triangular, aplanados, adosados a estructuras vasculares o pericisurales, con el aspecto de linfonodos intrapulmonares (imágenes 92, 109, 125, 145, 157, 163, 176, 204, 210 y 227). Grandes vasos mediastínicos de calibre y trayecto conservados. Placas ateromatosas cálcicas en aorta y vasos supraaórticos. No se observa derrame pleural. Leve cantidad líquido pericárdico en receso anterior. Corazón de tamaño normal. Calcificaciones en vasos coronarios. No se identifican linfonodos mediastínicos ni axilares aumentados de tamaño. Esqueleto torácico sin lesiones infiltrativas ni destructiva evidentes.
Impresión: Pequeños nódulos pulmonares de naturaleza indeterminada. Opacidades en vidrio esmerilado y pequeños focos de relleno alveolar subpleurales en lóbulo superior derecho y língula, con el aspecto de cambios post actínicos (neumonitis actínica). Asocia presencia de leve derrame pericárdico. Ateromatosis aortocoronaria y de vasos supraaórticos.